TC de tórax
Hallazgos: Calcificación muy severa de la válvula aórtica. La raíz aórtica presenta en este estudio no contrastado diámetros aproximados de 27 mm en la raíz, 38 mm en los senos de Valsalva y 33 mm en la unión sinotubular. Dilatación de la porción tubular de la aorta ascendente con diámetro de 47 mm a la altura de la arteria pulmonar. El arco aórtico tiene un diámetro aproximado de 36 mm, presentando origen convencional de los troncos supraaórticos. No hay calcificación significativa ni de la aorta ascendente, del arco ni tampoco de la aorta descendente. Aorta descendente de calibre normal, aproximadamente 22 mm. No hay calcificaciones del pericardio. No hay adenopatías mediastínicas. Pulmones bien expandidos, sin opacidades patológicas. Disminución difusa de la densidad del hígado, compatible con esteatosis.
Impresión diagnóstica: Esclerosis severa de la válvula aórtica. Dilatación de la aorta ascendente con diámetro máximo de 47 mm en la porción tubular.